Tomografía computada de tórax

Descripción de hallazgos:
Árbol traqueo bronquial principal permeable. Mínimo enfisema centroacinar de predominio superior. No se observan focos de condensación. Pequeños nódulos calcificados bilaterales, menores de 3 mm, benignos. En el segmento basal lateral del lóbulo inferior derecho, se observa nódulo de 10 mm alargado (imagen 295), con aspecto de linfonodo intrapulmonar. Superficie pleural sin alteraciones. Corazón de tamaño normal. No se observa derrame pericárdico. Grandes vasos mediastínicos de calibre y trayecto normales. Placa de ateroma calcificadas aórticas y de arterias coronarias. No se observa linfonodos mediastínicos aumentados de tamaño. Esqueleto torácico sin lesiones traumáticas ni infiltrativas evidentes.

Impresión diagnóstica:
Examen sin evidencias de diseminación torácica. Ateromatosis aórtica y de arterias coronarias.